Tomografía computada de tórax

Antecedentes:
Estenosis mitral severa, estudio preoperatorio.

Descripción de hallazgos:
Vía aérea principal permeable. No se observa focos de condensación ni nódulos pulmonares sospechosos. Atelectasias subsegmentarias en lóbulo medio, língula y lóbulos inferiores. Nódulo subpleural calcificado de 7 mm en el segmento medial del lóbulo medio, benigno. Grandes vasos del mediastino de calibre conservado. Corazón aumentado de tamaño a expensas de las aurículas, especialmente de la aurícula izquierda. Calcificaciones en el anillo valvular mitral. Calcificaciones parietales aórticas distribuidas en la región sinusal de la raíz aórtica y en el arco. No se observa placas calcificadas en la aorta ascendente tubular. Linfonodos mediastínicos de tamaño normal, varios de ellos calcificados. Esqueleto torácico sin lesiones destructivas.

Impresión:
Cardiomegalia, con crecimiento biauricular. Ateromatosis aórtica.